TC de tórax
Hallazgos: Árbol traqueo bronquial principal permeable. Engrosamiento bronquial difuso, asociado a bronquiectasias cilíndricas bilaterales de predominio en lóbulos inferiores. En el segmento basal lateral del lóbulo inferior derecho, destaca una bronquiectasia quística de 22 mm con contenido calcificado en su interior. Deformidad de la pared torácica derecha compatible con cambios post toracoplastía. Atelectasia de los segmentos apical y posterior del lóbulo superior derecho. Enfisema paraseptal y centrolobulillar moderado bilateral. Bandas parenquimatosas en los lóbulos inferiores, mayores a derecha. No se observa focos de condensación. Algunos nódulos calcificados menores de 3 mm en ambos campos pulmonares, benignos. No se observa nódulos de carácter sospechoso. Atenuación en mosaico pulmonar bilateral con escasas estructuras vasculares en las zonas de menor densidad, especialmente en el lóbulo inferior derecho. No se identifica derrame pleural ni neumotórax. Calcificaciones pleurales en el lóbulo inferior derecho. Superficie pericárdica sin alteraciones. Corazón de tamaño conservado. Ateromatosis cálcica coronaria y aórtica. No hay representación del segmento proximal de la arteria subclavia izquierda, en una extensión de aproximadamente 3 cm. No se observa linfonodos mediastínicos aumentados de tamaño, hay algunos calcificados, así como en el hilio izquierdo. Esqueleto torácico sin lesiones infiltrativas evidentes. Dilatación de la vía biliar extrahepática hasta 10 mm.
Impresión diagnóstica: Bronquiectasias bilaterales y signos de bronquiolitis constrictiva, mayores a derecha, que, junto con la atelectasia parcial del lóbulo superior derecho, las calcificaciones pleurales derecha y los cambios de la pared torácica, impresionan de aspecto secuelar post tuberculoso. Enfisema pulmonar. Oclusión proximal de arteria subclavia izquierda. Ateromatosis aortocoronaria.